Tomografía computada de tórax
Descripción de hallazgos: Árbol tráqueo-bronquial principal permeable. Grandes vasos mediastínicos de trayecto y calibre normal. No se observa nodulos pulmonares. Patron de atenuación en mosaico en ambos pulmones, asociado a bronquiectasias cilindricas mas evidentes en el lobulo inferior derecho. No se observa derrame pleural. No se observa linfonodos mediastínicos aumentados de tamaño. Corazón de tamaño normal.
Impresión diagnóstica: Sin evidencias de extension intratoracica de su enfermeda de base. Bronquiectasias cilindricas en lobulo inferior derecho. El patron de atenuación en mosaico sugiere compromiso obstructivo de la via aérea periferica.